TOMOGRAFÍA COMPUTADA DE TÓRAX
HALLAZGOS: Tráquea y bronquios permeables. Engrosamiento bronquial bilateral de predominio en los lóbulos inferiores. No se observa dilataciones bronquiales. Enfisema pulmonar centro lobulillar y paraseptal mayor en los lóbulos superiores. Opacidades lineales de aspecto residual en las regiones posteriores de los lóbulos inferiores. No se observan nódulos pulmonares sospechosos. No se observa derrame pleural. Grandes vasos de trayecto y calibre conservado. Corazón de tamaño normal. Pericardio sin alteraciones. Linfonodos hiliares y mediastínicos de tamaño normal.
IMPRESIÓN: Signos inflamatorios bronquiales. Enfisema pulmonar.